TC DE TÓRAX
HALLAZGOS: Árbol traqueobronquial principal permeable. Opacidades en vidrio esmerilado peribroncovasculares en lóbulos superior e inferior derechos, língula y lóbulo inferior a izquierda, asociados a algunas densidades centrolobulillares en vidrio esmerilado. Múltiples nódulos sólidos bilaterales, algunos subpleurales, en número mayor a 20, de hasta 7 mm. Enfisema centrolobulillar confluente predominio en lóbulos superiores. No se identifica derrame pleural. Engrosamientos pleurales en lóbulos superiores, con leve predominio posterior. Corazón de tamaño normal. Calcificación del plano valvular aórtico y en coronarias. Pericardio sin alteraciones. Grandes vasos mediastínicos de calibre y trayecto conservado. Ateromatosis parcialmente calcificada de aorta y vasos supraaórticos. Linfonodo paratraqueal inferior derecho de 12 mm. Esqueleto torácico sin lesiones agresivas. Nódulo calcificado retrohepático.
IMPRESIÓN DIAGNÓSTICA: Focos de vidrio esmerilado bilaterales, de aspecto inflamatorio. Nódulos pulmonares bilaterales de naturaleza indeterminada. Pequeña adenopatía paratraqueal inferior derecha. Enfisema pulmonar. Engrosamientos pleurales biapicales, inespecíficos. Ateromatosis coronaria, aórtica y de vasos supraaórticos.